INFORME DE TC DE TÓRAX
ANTECEDENTES CLÍNICOS: Observación tromboembolismo pulmonar. Se cuenta un TAC de tórax sin contraste de aproximadamente 3 horas.
HALLAZGOS: Adecuada opacificación de la arteria pulmonar y de sus ramas principales, identificando defectos de llene en ramas subsegmentarias para la língula y segmento basal posterior izquierdo, compatibles con tromboembolismo pulmonar. Corazón de tamaño normal, con adecuada relación del cámaras ventriculares. Tronco de la arteria pulmonar de 25 mm, de calibre normal. También se definido mejor una adenopatía hiliar izquierda de 12mm, posiblemente reactiva. Resto del estudio sin cambios.
IMPRESIÓN DIAGNÓSTICA: Tromboembolismo pulmonar de aspecto agudo de ramas subsegmentarias de la língula y lóbulo inferior derecho, sin signos de sobrecarga ventricular derecha.